Tomografía computada de tórax

Hallazgos:
Tráquea y bronquios principales permeables. No se observan focos de consolidación. Enfisema centrolobulillar avanzado y paraseptal bilateral, de predominio en lóbulos superiores. Nódulos pulmonares bilaterales sin cambios. Bronquiectasias aisladas en el lóbulo medio. Disminución de volumen del lóbulo superior izquierdo. Opacidad focal de aproximadamente 14 x 27 mm en el segmento apicoposterior del lóbulo superior izquierdo, de contornos irregulares, asociada a imágenes densas en su periferia, que realza más de 15 UH con el medio de contraste. Grandes vasos mediastínicos de trayecto y calibre normales, con algunas placas de ateroma calcificadas en al aorta y tronco supraaórticos. Corazón de tamaño conservado. No se observan linfonodos mediastínicos aumentados de tamaño.

Impresión:
Enfisema pulmonar. Lesión focal en el lóbulo superior izquierdo con realce mayor de 15 UH, lo que no permite discriminar entre lesión benigna o maligna. Nódulos pulmonares de naturaleza indeterminada. Ateromatosis cálcica de aorta y troncos supraaórticos.